Hallazgos: Árbol traqueo bronquial principal permeable. Múltiples nódulos pulmonares bilaterales, de distribución aleatoria, sin variación significativa con respecto a estudio previo. Los de mayor tamaño están localizados en el segmento basal anteromedial del lóbulo inferior izquierdo, hasta 9 mm (imagen 230 y 252). No han aparecido nuevos nódulos pulmonares. Atelectasia en banda crónicas en el lóbulo inferior izquierdo. Leve enfisema centrolobulillar. Pleura y pericardio sin alteraciones. Grandes vasos mediastínicos permeables y de calibre normal, con placas de ateroma parcialmente calcificadas parietales aórticas. Corazón de tamaño normal. Calcificaciones coronarias. No se observa linfonodos aumentados de tamaño. No se observa lesiones óseas de aspecto agresivo. Reservorio de quimioterapia subcutáneo pectoral derecho, con extremo de catéter en vena cava superior.
Impresión diagnóstica: Nódulos pulmonares sin variación con respecto estudio previo. Enfisema pulmonar. Ateromatosis aórtica y coronaria.